TOMOGRAFÍA COMPUTADA DE TÓRAX
HALLAZGOS: Examen limitado por artefacto de movimiento e inspiración insuficiente. Examen con buena opacificación de la arteria pulmonar y sus ramas. No se observan defectos de llene en el árbol arterial pulmonar compatibles con trombos. Tronco de la arteria pulmonar de 27 mm de diámetro. Corazón aumentado de tamaño, con relación VD/VI < 1. Severo derrame pericárdico. Severa dilatación aneurismática de la aorta ascendente que mide hasta 67 mm de diámetro, de paredes delgadas, sin signos de semiluna hiperdensa, ni disección, ni extravasación de contraste, ni cambios inflamatorios adyacentes. Moderada ateromatosis cálcica aórtica y de vasos supraaórticos que no determina estenosis significativa. No se observan linfonodos mediastínicos aumentados de tamaño. Leve derrame pleural bilateral, discretamente mayor izquierdo donde presenta algunos signos de loculación. Árbol traqueo-bronquial principal permeable. Pulmones poco insuflados, sin imágenes de condensación ni nódulos. Atelectasias subsegmentarias bilaterales, de predominio en los lóbulos inferiores mayores a izquierda. Leve enfisema pulmonar bilateral visible en ambos ápices, predominantemente centrolobulillar. Esqueleto torácico sin lesiones.
IMPRESIÓN: Examen sin evidencias de tromboembolismo pulmonar. Severa dilatación aneurismática de la aorta ascendente, sin signos de complicación. Severo derrame pericárdico. Cardiomegalia con predominio de dilatación de cavidades izquierdas. Leve derrame pleural bilateral, con algunos signos de loculación a izquierda. Atelectasias subsegmentarias bilaterales, de predominio en los lóbulos inferiores mayores a izquierda. Ateromatosis cálcica aórtica, de vasos supra aórticas y coronarias. Leve enfisema pulmonar.